TOMOGRAFÍA COMPUTADA DE TÓRAX

HALLAZGOS:
Tráquea y bronquios principales permeables. Tubo endotraqueal con extremo distal a 39 mm de la carina. Ascenso del hemidiafragma derecho. Mínimo enfisema paraseptal. Derrame pleural bilateral de moderada cuantía asociado a atelectasia casi completa de ambos lóbulos inferiores y parcial del lóbulo medio. No se observan focos de condensación en el parénquima pulmonar insuflado. Algunas áreas de realce heterogéneo en el parénquima pulmonar colapsado del lóbulo inferior izquierdo. Pericardio fino, sin derrame. Corazón de tamaño normal. Grandes vasos mediastínicos permeables y de calibre conservado. Catéter venoso central con extremo distal en el atrio derecho. No se observan linfonodos mediastínicos mayores a 10 mm. Sonda de alimentación que avanza al abdomen. Fractura por aplastamiento del cuerpo vertebral de D7, de aspecto no reciente. Secuela de fracturas en los arcos costales cuarto, quinto y sexto derechos y quinto izquierdo.

IMPRESIÓN DIAGNÓSTICA:
Derrame pleural bilateral con atelectasias de lóbulos inferiores y medio. Fractura con aplastamiento de un cuerpo vertebral dorsal medio. Secuelas de fracturas en arcos costales bilaterales.